Hallazgos:
Tráquea y bronquios principales permeables. Pulmones adecuadamente insuflados, sin imágenes de condensación. Pequeña opacidad periférica periférica aplanada en el lóbulo superior izquierdo (imagen 94) posiblemente de origen inflamatorio. En el lóbulo superior derecho se observan nódulos sólidos de 3 mm (imagen 68, 98). Muy escasas bullas aisladas. No observo lesiones destructivas en el esqueleto torácico. Corazón y grandes vasos de calibre y trayecto normal, no se evidencian adenopatías mediastínicas. No hay signos de derrame pleural, ni pericárdico. La imagen de abdomen superior se observa litiasis calcificada del conducto pancreático, múltiples calcificaciones y acentuada dilatación del conducto pancreático asociada a atrofia del parénquima del cuerpo y la cola.

Impresión:
Mínimo enfisema caracterizado por bulas aisladas. Pequeño foco periférico del lóbulo superior izquierdo, y diminutos nódulos pulmonares indeterminados, se sugiere controlar con tomografía en seis meses. Signos de pancreatitis crónica y litiasis del conducto pancreático.